Tomografía computada de tórax

Descripción de hallazgos:
Reservorio de quimioterapia infraclavicular izquierdo con extremo distal en vena cava superior. Árbol tráqueo-bronquial principal permeable. Grandes vasos mediastínicos de trayecto y calibre normal. En el pulmón derecho se observan dos linfonodos cisurales y opacidades nodulares no mayores de 5 mm. en el lóbulo medio e inferior. A izquierda hay dos nódulos en el segmento basal posterior, ovalados y bien definidos de 5.5 y 4 mm. Hay una opacidad nodular pequeña de 4 mm. en el segmento basal lateral izquierdo y un nódulo de 3 mm en el lóbulo superior izquierdo, periférico. No se observa derrame pleural. No se observa linfonodos mediastínicos aumentados de tamaño. Corazón de tamaño normal.

Impresión:
Nódulos pulmonares menores de 10 mm de naturaleza indeterminada. Se sugiere controlar.